Tomografía computada de tórax
Descripción de hallazgos: Examen limitado por artefacto de movimiento. Árbol traqueo-bronquial principal permeable. Foco de condensación en el segmento superior del lóbulo inferior derecho y otros pequeños focos en el segmento apical del lóbulo superior derecho, segmentos lateral y medial del lóbulo medio y segmento basal posterior del lóbulo inferior derecho. Además se visualizan algunas imágenes en vidrio esmerilado en el lóbulo superior izquierdo. Pequeñas bandas atelectásicas lineales en la base pulmonar izquierda. No se observa derrame pleural. Corazón aumentado de tamaño. Leve derrame pericardico. Arteria pulmonar aumentada de calibre, mide 36 mm. Aorta de calibre y trayecto normales. Adenopatía paratraqueal inferior derecha de 10 mm y paraaórtica de 13 mm medidos en su eje menor. Esqueleto torácico sin lesiones. Catéter venoso yugular derecho con extremo en vena cava superior. Sonda enteral avanzada a estómago.
Impresión diagnóstica: Condensaciones pulmonares multifocales bilaterales, la mayor en el segmento superior del lóbulo inferior derecho y asociadas a imágenes de vidrio esmerilado en pulmón izquierdo, posiblemente de etiología infecciosa. Se sugiere controlar. Aumento de calibre de la arteria pulmonar, que pudiese traducir hipertensión pulmonar. Cardiomegalia asociado a leve derrame pericardico. Adenopatías mediastínicas.